TOMOGRAFÍA COMPUTADA DE TÓRAX

HALLAZGOS:
Tráquea y bronquios de calibre normal, permeables. Derrame pleural laminar bilateral. Atelectasias subsegmentaria basales. No se identifica áreas de condensación ni lesiones nodulares pulmonares. Corazón de tamaño normal. Calcificaciones en arterias coronarias. Arteria pulmonar de calibre normal. Aorta de de calibre y trayecto normales, con placas de ateroma calcificadas en las paredes. Catéter epicutáneo izquierdo con extremo distal en vena cava superior. Catéter de reservorio quimioterapia subclavio derecho con extremo distal en yugular ipsilateral. No se identifica adenopatías mediastínicas. No se identifica lesiones óseas de carácter destructivo. Glándula tiroides con aumento de tamaño del lóbulo derecho, con pequeñas imágenes nodulares hipodensas. Nódulo mamario previo de 17 mm izquierdo, concordante con antecedente clínico.

IMPRESIÓN:
Derrame pleural bilateral laminar. Ateromatosis aortocoronaria.